Descripción de hallazgos:
Árbol traqueobronquial principal permeable. Escasas secreciones traqueales que se movilizan con la tos. Pulmones adecuadamente insuflados. No se identifican condensaciones ni nódulos sospechosos. Enfisema paraseptal leve, de predominio en ápices. Finas bandas atelectásicas subsegmentarias bibasales. Superficies pleurales y pericardio sin alteraciones. Corazón de tamaño normal. Grandes vasos mediastínicos de trayecto y calibre normales. Pequeña placa ateromatosa parcialmente calcificada en el arco aórtico. Linfonodos mediastínicos e hiliares dentro límites normales. Esqueleto torácico sin lesiones agresivas. Cambios degenerativos en columna dorsal. En los cortes superiores del abdomen se identifican algunas lesiones focales de aspecto quísticas en el riñón izquierdo.

Impresión:
Enfisema pulmonar. Ateromatosis aórtica.